Antecedentes: Control nódulo pulmonar lóbulo inferior derecho 9 mm. Todo
Descripción de hallazgos: Tráquea y bronquios principales permeables. Estructuras vasculares mediastínicas de calibre normal. Discreta tortuosidad del tronco arterial braquiocefálico derecho. Ateromatosis cálcica aórtica y de vasos supraaórticos. El nódulo sólido del lóbulo inferior derecho (imagen 157) con calcificaciones centrales, no presenta cambios significativos comparado con tomografía computada previa del año 2016. Se asocia a una densidad lineal aspecto residual. No han aparecido otros nódulos pulmonares sospechosos. Fina banda atelectásica lingular inferior. No se observa linfonodos mediastínicos aumentado de tamaño. Corazón de tamaño normal. Pericardio fino. Numerosas calcificaciones en territorio de arterias coronarias. Escasas calcificaciones en el plano valvular aórtico. Ascenso de la cúpula frénica derecha, sin cambios.
Impresión: Nódulo sólido del lóbulo inferior derecho de aspecto benigno (estable desde el año 2016 y con calcificaciones centrales). Ateromatosis aórtica y coronaria. Esclerosis calcificada de la válvula aórtica.